TOMOGRAFÍA COMPUTADA DE TÓRAX

HALLAZGOS:
Tráquea y bronquios principales permeables. No se observan imágenes de condensación. Tenues opacidades periféricas en vidrio esmerilado en el segmento apical de lóbulo superior derecho. Opacidad nodular subpleural basal izquierda de 10 mm y de bordes mal definidos (imagen 237). Nódulos subpleurales en el segmento basal posterior del lóbulo inferior derecho de 4 mm (imagen 214) y en segmento basal lateral del lóbulo inferior izquierdo de 5mm (imagen 234). Nódulos pericisurales derechos de morfología poligonal, con el aspecto de del linfonodos intrapulmonares. Pericardio sin alteraciones. No se observa derrame pleural. Pequeño defecto de fusión en el aspecto posteromedial del hemidiafragma izquierdo, sin herniación. Corazón de tamaño normal. No se observan adenopatías mediastínicas. Algunos linfonodos axilares de morfología redondeada. Esqueleto torácico sin lesiones destructivas ni infiltrativas evidentes. En segmentos visibles del abdomen se observan colelitiasis sin cambios postquirúrgicos de

IMPRESIÓN DIAGNÓSTICA:
Tenues opacidades en vidrio esmerilado en lóbulo superior derecho, que pueden ser de origen inflamatorio infeccioso. Opacidad nodular en lóbulo inferior izquierdo de naturaleza indeterminada, que se sugiere controlar en 3 meses.